Informe de TC de tórax
Descripción de hallazgos: Válvula aórtica bicúspide, sin rafe, con sus velos levemente engrosados y calcificados, de movilidad normal. Aorta torácica de trayecto conservado en todos sus segmentos, con dilatación a nivel de la aorta ascendente. Las medidas de la aorta son los siguientes: Segmento Medida (mm) Anillo valvular aórtico 33 x 30 Porción sinusal 38 x 33 Unión sino-tubular 30 Aorta ascendente proximal 45 x 44 Aorta ascendente distal 35 x 35 Arco aórtico transverso 23 x 24 Arco aórtico distal 22 x 20 Istmo 21 x 20 Aorta descendente 21 x 20 Aorta infradiafragmática 19 x 18 Aorta a la altura del tronco celíaco 18 x 17 Aorta a la altura de la arteria mesentérica superior 16 x 16 Aorta a la altura de las arterias renales 15 x 14 Aorta infrarrenal 14 x 13 Tronco de la arteria pulmonar de 24 mm de diámetro. Corazón de tamaño normal. Linfonodos mediastínicos de tamaño normal. Superficies pleurales y pericardio sin alteraciones. Árbol traqueo-bronquial principal permeable. Pulmones adecuadamente insuflados, sin imágenes de condensación ni nódulos. Fractura antigua del aspecto posterior del 6to arco costal izquierdo
Impresión: Válvula aórtica bicúspide tipo 0, con discreta esclerosis cálcica. Dilatación de la aorta ascendente, con diámetro máximo de 45 mm. Fractura antigua costal izquierda.